Descripción de hallazgos:
Árbol tráqueo-bronquial principal permeable. No se observa foco de condensación. Tres pequeños nódulos periféricos de hasta 3 mm en el lóbulo medio y tres en el lóbulo superior derecho. No se observa derrame pleural ni pericárdico. Cámaras cardíacas de tamaño normal. Vasos mediastínicos de calibre normal. No se observa linfonodos mediastínicos aumentados de tamaño. Nódulos tiroideos bilaterales de hasta 17 mm. Pequeña hernia diafragmática posterior izquierda con contenido adiposo.

Impresión:
Pequeños nódulos pulmonares derechos de naturaleza indeterminada. Nódulos tiroideos.